TC de tórax

Hallazgos:
Examen técnicamente adecuado, con buena opacificación de la arteria pulmonar y sus ramas. No se observan defectos de llene en el árbol arterial pulmonar compatibles con trombos. Tronco de la arteria pulmonar mide 21 mm. Grandes vasos mediastínicos permeables, de trayectos y calibres conservados. Catéter venoso central de inserción periférica izquierdo con extremo distal en vena cava superior. Corazón de tamaño normal, con relación VD/VI menor a 1. Stents coronarios. No se observan linfonodos hiliares ni mediastíncos aumentados de tamaño. Superficies pleurales y pericardio sin alteraciones. Árbol traqueo bronquial principal permeable, cánula traqueal bien posicionada. Escasas secreciones traqueales bajas. Significativa menor extensión y densidad de las condensaciones, las que en su mayoría han sido reemplazadas por tenue vidrio esmerilado, persistiendo focos de condensación retráctiles peribroncovasculares y otros periféricos arciformes y perilobulillares, que determinan disminución de volumen y distorsión arquitectural pulmonar. Sonda enteral con extremo distal en cuerpo gástrico. No se observan lesiones óseas destructivas.

Impresión diagnóstica:
Sin evidencia de tromboembolismo pulmonar. Significativa regresión del compromiso parenquimatosos pulmonar, con persistencia de focos neumónicos con signos de organización. Resto sin cambios significativos que consignar.